Tomografía computada de tórax
Hallazgos: Tráquea y bronquios principales permeables y de calibre normal. En el parénquima pulmonar no se observan focos de condensación . El nódulo del lóbulo superior derecho no presenta cambios en su tamaño ni morfología, mide 6 mm. No han aparecido otros nódulos. No se observa derrame pleural. Grandes vasos de configuración y calibre conservado. No se observan linfonodos hiliares o mediastínicos aumentados de tamaño. Corazón de tamaño normal.
Impresión diagnóstica: El nódulo pulmonar visible en estudio previo no presenta variaciones al comparar con estudio anterior. No se han agregado hallazgos sugerentes de un proceso infeccioso pulmonar.